DESCRIPCIÓN DE HALLAZGOS: Vía aérea principal permeable. Tubo traqueal a 52 mm de la carina. Secreciones en el lumen de la tráquea. Atelectasia de los segmentos basales anterior y lateral del lóbulo inferior derecho y basal posterior del lóbulo inferior izquierdo. No se observa condensaciones ni nódulos sospechosos. Leve disminución de tamaño y densidad de la opacidad nodular focal del segmento medial del lóbulo medio. No se observa derrame pleural. Grandes vasos mediastínicos permeables. By-pass carótido - subclavio izquierdo, permeable. Prótesis metálica desde el arco aórtico hacia la aorta descendente, sin cambios. Corazón de tamaño normal, no se observa derrame pericárdico. Catéter epicutáneo derecho con extremo distal en vena cava superior y catéter yugular derecho con extremo distal en aurícula derecha. Catéter yugular izquierdo con extremo distal en vena innominada. Sonda enteral avanzada a estómago. No se observa lesiones óseas destructivas. Leve disminución de altura anterior de cuerpos vertebrales dorsales medios. Signos de edema de las partes blandas dorsales y toracoabdominales. Nódulos tiroideos hipodensos bilaterales.